HALLAZGOS: Árbol traqueo-bronquial principal permeable. Leve dilatación y engrosamiento de paredes bronquiales en el lóbulo medio y lóbulo inferior izquierdo, asociado a patrón en mosaico de perfusión, que se acentúa con los cortes en espiración. Opacidades lineales bibasales, en língula, lóbulo medio y apicales derechas de aspecto residual, asociadas a algunas bronquiolectasias por tracción y signos de disminución de volumen. No se identifican imágenes de condensación ni nódulos sospechosos. Superficies pleurales sin alteraciones. Quiste paracardiaco derecho, de 47 mm. Corazón aumentado de tamaño. El tronco de la arteria pulmonar se observa dilatado, mide 46 mm. Las arterias pulmonares lobares y segmentarias también se observan aumentadas de calibre. Dilatación de la aorta ascendente y arco aórtico. Aneurisma sacular parcialmente trombosado desde el aspecto ínfero lateral izquierdo de la pared del arco aórtico , con calcificaciones parietales, de 47 x 40 x 40 mm en sus diámetros transverso, ánteroposterior y longitudinal respectivamente, con un cuello de 7 mm. El diámetro máximo de la aorta este nivel es de 7,5 cm. No se observan signos de complicación actual. Las medidas de los segmentos de la aorta son los siguientes: - Anillo aórtico: 26 mm. - Seno aórtico: 42 mm - Union sino tubular: 37 mm - Aorta ascendente: 42 mm - Aorta ascendente superior: 37 mm - Arco aórtico: 31 mm (de 7,5 cm a la altura del aneurisma). - Aorta descendente: 30 mm No se observan linfonodos mediastínicos ni hiliares mayores a 10 mm. Esqueleto torácico sin lesiones traumáticas ni infiltrativas evidentes.
IMPRESIÓN: Aterosclerosis aórtica. Aneurisma sacular del arco aórtico parcialmente trombosado. Dilatación de aorta ascendente con compromiso de la raíz aórtica. Signos de hipertensión pulmonar. Cardiomegalia. Signos de atrapamiento aéreo y leve dilatación bronquial.